Informe de TC de tórax
Hallazgos: Espacio post neumonectomía, sin cambios, con engrosamiento parietal irregular, sin cambios con respecto a tomografía previa. Aorta y ramas principales permeables. Arteria pulmonar de calibre normal a nivel del tronco, sin defectos de llenado en sus ramas principales ni segmentarias a derecha. Linfonodo mediastínico pretraqueal de 15 mm de diámetro, sin cambios con respecto a tomografía previa. En el lóbulo superior derecho se observa un foco de condensación, con densidades de vidrio esmerilado adyacentes, y una zona más confluente paracisural de configuración nodular, de aproximadamente 2,5 cm de diámetro. En el segmento superior del lobulo inferior derecho se observa otro foco de relleno alveolar. Nódulo de 4 mm en el segmento lateral del lobulo medio. En examen del 2009 ya estaba presente y media 5 mm. Nódulo de 6 mm en el segmento basal lateral del lobulo inferior derecho, no visible en examen previo. Derrame pleural basal derecho de leve cuantía. Por su disposición impresiona encapsulado. Nódulo tiroídeo izquierdo de 27 mm de diámetro mayor, sin cambios. Ascitis perihepática.
Impresión diagnóstica: Focos deondensación pulmonar derechos con un area mas confluente nodular que se sugiere controlar. Pequeños nódulos de aspecto indeterminado, uno de ellos de aparición reciente. Pequeño derrame pleural derecho, probablemente encapsulado. Ascitis.